Tomografía computada de tórax

Descripción de hallazgos:
Árbol tráqueo-bronquial principal de calibre normal y permeable. Pulmones regularmente insuflados, sin condensación ni nódulos evidentes. No hay derrame pleural ni neumotórax. Aorta torácica, troncos arteriales supra aórticos y arteria pulmonar de calibre normales y permeables. Corazón de tamaño normal, sin derrame pericardico. No se observa linfonodos mediastínicos mayores a 10 mm.

Impresión diagnóstica:
Examen sin hallazgos patológicos.